TC de tórax

Hallazgos:
Árbol tráqueo-bronquial principal permeable. Tubo endotraqueal a 3 cm de la carina. Grandes vasos mediastínicos de trayecto y calibre normal. Extensos focos de condensación lobar bilateral con gradiente anteroposterior, respetando parcialmente el segmento anterior de lóbulo superior derecho y segmentos basales del inferior izquierdo. Destaca en segmento anterior del lóbulo superior izquierdo, un área de menor densidad en el espesor de la condensación sin trama vascular de 27 mm sospechoso de un foco de necrosis pulmonar. Leve derrame pleural bilateral. No se observa linfonodos mediastínicos aumentados de tamaño. Corazón de tamaño normal.

Impresión:
Extensa condensación pulmonar bilateral que puede corresponder a neumonia. Foco de condensación con necrosis central en el segmento anterior del lóbulo superior izquierdo. Leve derrame pleural bilateral.